TC de tórax

Hallazgos:
Árbol tráqueo-bronquial principal permeable. Grandes vasos mediastínicos de trayecto y calibre normal. Pulmones de volumen conservado. Nódulo paracisural de 2 mm de diámetro en el lóbulo medio. No se observa imagenes sugerentes de compromiso pulmonar intersticial. No se observa derrame pleural. No se observa linfonodos mediastínicos aumentados de tamaño. Remanente tímico en mediastino anterior, algo mayor que lo esperado para la edad de la paciente, Corazón de tamaño normal.

Impresión:
Nódulo pulmonar de naturaleza indeterminada. Discreto aumento del tejido tímico en relación a la edad de la paciente ¿hiperplasia tímica?